Tomografía computada de tórax

Hallazgos:
Aorta torácica y troncos supraaórticos permeables, de calibre y trayecto conservados. Tronco de la arteria pulmonar de calibre normal, mide 26 mm de diámetro, sin trombos en sus ramas principales. No se identifican lesiones vasculares mediastínicas. Corazón de tamaño normal, no se observa derrame pericárdico. Linfonodos mediastínicos de tamaño normal. Moderada cantidad de hemoneumotórax derecho. No se identifica derrame pleural ni neumotórax a izquierda. Árbol traqueo-bronquial principal permeable. Pulmones hipoinsuflados con algunos artefactos de movimiento, lo que disminuye la calidad de la imagen. No se identifican imágenes de condensación ni nódulos sospechosos evidentes. Banda atelectásica subsegmentaria del lóbulo medio. Tenues opacidades en vidrio esmerilado del lóbulo inferior derecho. Esqueleto torácico sin lesiones traumáticas ni infiltrativas evidentes. En la pared torácica anterior derecha, adyacente a las costillas 5 y 6, se identifica el trayecto de entrada de la lesión penetrante, el que se asocia a extravasación del medio contraste en el plano muscular compatible con sangrado activo, y a leve enfisema de partes blandas. La lesión penetrante presenta extensión caudal transdiafragmática determinando una laceración hepática en el segmento IVa de 80 x 26 x 21 mm en sus diámetros mayores, la cual presenta extravasación del medio contraste compatible con sangrado activo. En los demás segmentos visibles del abdomen se identifica una lesión quística renal izquierda parcialmente visualizado de hasta 38 mm de diámetros. No se observa líquido libre peritoneal ni neumoperitoneo.

Impresión:
Lesión penetrante toracoabdominal anterior derecha, que determina sangrado activo de la laceración hepática derecha y de la pared torácica, con moderado hemoneumotórax, según lo descrito.